HALLAZGOS:
Enfisema centrolobulillar con bulas de predominio a izquierda de hasta 64mm. Signos de fibrosis difusa de predominio periférico y basal, con mayor compromiso hacia el aspecto no dependiente, determinados por opacidades reticulares asociadas a opacidades en vidrio esmerilado, bronquiectasias por tracción y panalización. Han regresado las áreas de vidrio esmerilado al comparar con examen previo y sólo persisten en las áreas de fibrosis y reticulado. No se observan imágenes de condensación ni nódulos pulmonares. Árbol tráqueo-bronquial principal permeable. Grandes vasos mediastínicos de trayecto y calibre normal. No se observa derrame pleural. Linfonodos mediastínicos sin cambios. Corazón de tamaño normal.

IMPRESIÓN DIAGNÓSTICA:
Enfermedad intersticial fibrosa con patrón UIP asociado a enfisema. Regresión de los focos de condensación y vidrio esmerilado visibles en estudios anteriores.